Informe de TC de tórax

Hallazgos:
Tráquea y bronquios principales permeables, de calibre conservado. Se observan al menos seis nódulos pulmonares sólidos, el mayor de ellos de 7 mm ubicado en el segmento basal anterior del lóbulo inferior derecho, sin cambios respecto a exámenes previos. No se observa nuevos nódulos. No se observan imágenes de condensación. Estructuras vasculares permeables, con aorta ascendente de calibre aumentado, de 49 mm, sin variaciones respecto a exámenes previos. Calcificaciones parietales aórticas. No se observan linfonodos aumentados de tamaño. Corazón de tamaño normal. No se observa derrame pleural. En cortes abdominales se ve esteatosis hepática y litiasis renal izquierda.

Impresión:
Nódulos pulmonares sin cambios respecto a examenes previos.